TOMOGRAFÍA COMPUTADA DE TÓRAX

DESCRIPCIÓN DE HALLAZGOS:
Tráquea y bronquios principales permeables, de calibre normal. Parénquima pulmonar de estructura normal, sin focos de condensación. No se observa derrame pleural. Grandes vasos de trayecto normal. Atelectasia del segmento medial del LM. La aorta ascendente mide 34 mm. y la descendente 34 mm., leve dilatación fusiforme de aorta descendente hasta 38 mm. Se presentan calcificaciones parietales. El tronco de la arteria pulmonar mide 25 mm. Corazón de tamaño normal. No se observa derrame pericárdico linfonodos mediastínicos, hiliares y parietales normales.

IMPRESIÓN:
Ateromatosis aórtica, leve dilatación del segmento descendente. Atelectasia parcial del LM.